Descripción de hallazgos: Aorta torácica permeable, sin hematomas parietales ni flap de disección. Discreta ateromatosis marginal del arco aórtico. Medidas de la aorta: Segmento Medida (mm) Anillo valvular aórtico 26 x 28 Porción sinusal 42 x 42 x 44 Unión sino-tubular 48 x 46 Aorta ascendente proximal 48 x 45 Aorta ascendente distal 38 x 36 Arco aórtico transverso 42 x 39 Arco aórtico distal 43 x 42 Istmo 44 x 44 Aorta descendente 36 x 34 Aorta supradiafragmática 30 x 29 Como variante anatómica la arteria vertebral izquierda nace desde el arco aórtico. Tronco de la arteria pulmonar de calibre normal, mide 27 mm de diámetro. Corazón de tamaño normal. Calcificaciones coronarias. Linfonodos mediastínicos de tamaño normal. Superficies pleurales y pericardio sin alteraciones. Árbol traqueo-bronquial principal permeable. Ascenso leve del hemidiafragma izquierdo. Pulmones sin imágenes de condensación ni nódulos sospechosos. Bandas atelectásicas língula, lóbulo medio y región medial del lóbulo inferior izquierdo. Esqueleto torácico sin lesiones. Nódulo ovalado bien definido con densidad de tejido adiposo de 40 mm a nivel 5to - 6to arcos costales anteriores derechos, sobre el plano muscular.
Impresión diagnóstica: Dilatación de raíz aórtica, aorta ascendente y arco aórtico. Ateromatosis aórtica y coronaria. Nódulo de estirpe lipomatosa en pared torácica derecha, posiblemente lipoma.